TC de tórax

Descripción de hallazgos:
Tráquea y vía aérea central permeable. En comparación a estudio previo ha disminuido significativamente el tamaño del foco de consolidación de los segmentos basales del lóbulo inferior derecho, persiste un área de atelectasia pasiva, sin evidencias de cavitación. Mínimo derrame pleural laminar, con un espesor de no más de 5 mm. Presenta realce de las hojas pleurales. En el campo izquierdo no hay focos de consolidación ni tampoco derrame pleural. Moderado enfisema pulmonar y escasos focos de fibrosis cortical. No observo adenopatías mediastínicas. Corazón y vasos de calibre y trayecto normal. Moderada elevación del hemidiafragma derecho.

Impresión:
Control de neumonia y derrame pleural derechos, que han disminuido al comparar con estudio previo, persiste una atelectasia pasiva de los segmentos basales del lóbulo inferior derecho. Mínimo derrame pleural residual derecho, de aspecto organizado. Leve enfisema pulmonar asociado a fibrosis.